Tomografía computada de tórax

Hallazgos:
Catéter de quimioterapia con su extremo distal en vena cava superior. Árbol tráqueo-bronquial principal permeable. Grandes vasos mediastínicos de trayecto y calibre normal. Pulmones bien insuflados, sin evidencias de condensación, ni nódulos. No se observa derrame pleural. No se observa linfonodos mediastínicos aumentados de tamaño. Corazón de tamaño normal. Persiste aumento de tamaño del timo, sin variación significativa en comparación a examen previo.

Impresión diagnóstica:
Examen sin signos de diseminación intratorácica de patología de base.